Informe de TC de tórax

Hallazgos:
Árbol traqueo-bronquial principal permeable. Engrosamiento bronquial difuso bilateral, de predominio en lóbulos superiores. Se observan algunas pequeñas opacidades nodulares periféricas en vidrio esmerilado , posiblemente secundaria a bronquiolitis respiratoria asociada a hábito tabaquico. Nódulo pulmonar sólido de 4 mm en lóbulo superior derecho (imagen 68) y otra en vidrio esmerilado de la língula (imagen 135). Finas bandas atelectásica basales izquierdas y en LM. Superficies pleurales y pericardio sin alteraciones. Corazón de tamaño normal. Grandes vasos mediastínicos de trayecto y calibre normales. Ateromatosis calcificada en arco de la aorta. No se observan linfonodos mediastínicos aumentados de tamaño. Esqueleto torácico sin lesiones traumáticas ni infiltrativas evidentes.

Impresión:
Pequeñas opacidades nodulares, posiblemente en contexto de bronquiolitis respiratoria. Nódulo pulmonar sólido y el lóbulo en vidrio esmerilado, de aspecto indeterminado. Ateromatosis aórtica.